HALLAZGOS: Aorta ascendente, arco aortico y aorta torácica descendente de calibre normal, sin imágenes de diseccion ni placas de ateroma calcificadas. Arteria pulmonar de calibre conservado. Árbol tráqueo-bronquial principal permeable. Pulmones bien insuflados, sin sombras de condensación ni nódulos. No se observa derrame pleural ni neumotórax. No se observa linfonodos mediastínicos aumentados de tamaño. Corazón de tamaño normal. Nódulo tiroideo derecho de 12mm.
IMPRESIÓN: Nódulo tiroídeo derecho.